HALLAZGOS: Tráquea y bronquios principales permeables. Estructuras vasculares mediastínicas de trayecto y calibre normales. No se observa linfonodos mediastínicos aumentados de tamaño. No se observan nódulos pulmonares sospechosos. Corazón de tamaño normal. Pericardio fino.
IMPRESIÓN DIAGNÓSTICA: Sin hallazgos patológicos significativos.